Informe de TC de tórax

Hallazgos:
Árbol traqueo-bronquial principal permeable. Condensación basal posterior y lateral derecha, con imagen ovalada de pared hipercaptante y centro hipodenso, compatible con colección en su periferia. Se asocia a leve cantidad de derrame pleural ipsilateral. Bandas atelectásicas bibasales y en lóbulo medio. Corazón de tamaño normal. Pericardio fino. Grandes vasos mediastínicos de trayecto y calibre normales. No se observan linfonodos mediastínicos aumentados de tamaño. Adenopatía hiliar derecha de 10 mm. Esqueleto torácico sin lesiones destructivas.

Impresión:
Neumonía del lóbulo inferior derecho complicada, con imagen sugerente de colección en su periferia y leve derrame pleural ipsilateral. Adenopatía hiliar derecha que impresiona secundaria al proceso infeccioso.